TC DE TÓRAX
HALLAZGOS: Examen técnicamente adecuado, con buena opacificación de la arteria pulmonar y sus ramas. Se observa defecto de llene en el árbol arterial pulmonar compatible con trombo en la arteria basal anterior del LID distal a compresión extrínseca de adenopatías hiliares. Tronco de la arteria pulmonar de 26 mm de diámetro. Cámaras cardiacas de tamaño conservado, con relación VD/VI < 1. Grandes vasos mediastínicos sin alteraciones. Catéter venoso en aurícula derecha, sin cambios. Nódulos y masas pulmonares descritos previamente sin cambios significativos. Adenopatías mediastínicas e hiliares bilaterales, sin cambios. Ya no se observa derrame pleural. Esqueleto torácico sin lesiones.
IMPRESIÓN: Trombo en la arteria del segmento basal anterior del LID. Metástasis pulmonares y adenopatías mediastínicas e hiliares, sin cambios.